TC de tórax
Hallazgos: Árbol traqueobronquial principal permeable. Pequeño traqueocele posterolateral derecho. No se observan focos de condensación. Pequeño nódulo subpleural en el segmento posterior del lóbulo superior derecho (imagen 53) de 3 mm, sin cambios con respecto a estudio previo. Superficies pleurales y pericardio sin alteraciones. Grandes vasos mediastínicos de calibre y trayecto conservados. Algunas placas de ateroma calcificadas en arco aórtico y arterias coronarias. Corazón de tamaño normal. Linfonodos paracardiacos derechos de hasta 8 mm de diámetro menor, sin variaciones. Esqueleto óseo torácico sin lesiones de aspecto agresivo.
Impresión: Pequeño nódulo pulmonar derecho sin cambios con respecto a estudio previo. Adenopatías paracardiacas derechas sin cambios. Ateromatosis cálcica aortocoronaria.